Tomografía computada de tórax
Hallazgos: Pulmones poco insuflados. Vía aérea central vesical permeable. Derrame pleural con discreto componente intracisural bilateral, leve a derecha y moderado a izquierda. No se identifican focos de condensación ni nódulos sospechosos. Atelectasias subsegmentarias en ambas bases pulmonares Leve engrosamiento liso de los septos y tenues opacidades en vidrio esmerilado mayores en lóbulo inferior izquierdo, de aspecto congestivo. Engrosamiento de los bronquios del lóbulo inferior izquierdo. Leve derrame pericárdico. Corazón de tamaño aumentado de forma global. Calcificaciones coronarias. Menor densidad del pool vascular de las cámaras cardiacas respecto al miocardio. Aorta torácica de calibre normal, con placas parietales cálcicas. Calcificaciones parietales en arterias subclavias. Tronco de la arteria pulmonar de 29 mm. No identifico linfonodos mediastínicos mayores de 10 mm. Esqueleto torácico sin lesiones agresivas evidentes.
Impresión diagnóstica: Signos de congestión pulmonar. Cardiomegalia. Derrame pleural bilateral, mayor a izquierda donde es moderado y leve derrame pericárdico. Ateromatosis aórtica, coronaria y de vasos supraaórticos. Signos tomográficos de anemia.